Tomografía computada de tórax

Hallazgos:
El pequeño nódulo de 3 mm del lóbulo superior izquierdo y el nódulo de 4 mm del lóbulo inferior izquierdo no presentan cambios al comparar con estudio anterior. No se observan otros nódulos. No se observa derrame pleural. Grandes vasos de trayecto y calibre conservado. Vía venosa con extremo en vena cava superior. Corazón de tamaño normal. Pericardio sin alteraciones. Linfonodos hiliares y mediastínicos normales. Nódulo tiroideo izquierdo sin variaciones.

Impresión:
Nódulos pulmonares sin cambios al comparar con estudio anterior.